TOMOGRAFÍA COMPUTADA DE TÓRAX
DESCRIPCIÓN DE HALLAZGOS: Vía aérea principal permeable, con secreciones en el lumen de la tráquea. No se observa focos de condensación ni nódulos pulmonares sospechosos. Derrame pleural laminar bilateral, algo mayor a izquierda. No se observa neumotórax. Grandes vasos mediastínicos permeables y de calibre conservado. Corazón de tamaño conservado, no se observa derrame pericárdico. Calcificaciones en arterias coronarias. Linfonodos mediastínicos de tamaño normal. Esqueleto torácico sin lesiones destructivas.
IMPRESIÓN DIAGNÓSTICA: Derrame pleural laminar bilateral. Ateromatosis coronaria.